TC de tórax

Hallazgos:
Árbol traqueo-bronquial principal permeable. Atelectasias subsegmentarias bibasales. No se observan focos de condensación ni nódulos sospechosos. No se observa engrosamiento ni derrame pleural. Corazón de tamaño normal, con normal relación entre VD y VI. No se observa derrame pericárdico. Aorta ascendente con dilatación aneurismática de hasta 42 mm, con un hematoma intramural que compromete desde la raíz de aproximadamente 4 mm de espesor, hallazgo ya visible en estudio anterior. No impresiona existir compromiso de los vasos coronarios ni de los troncos supraaórticos. No se observa imágenes de disección. Prótesis valvular aórtica. La aorta descendente torácica descendente también se encuentran algo dilatada, mide 44 mm, sin cambios. Ateromatosis calcificada aortocoronaria. Tronco supraaórticos de trayecto y calibre normales. No se observan adenopatías hiliares ni mediastínicas. El tronco de la arteria pulmonar mide 30 mm. No hay imágenes que sugieran TEP en las ramas pulmonares principales. Bocio intratorácico.

Impresión:
Hematoma intramural de la aorta ascendente, sin cambios. Dilatación aneurismática de la aorta torácica ascendente y descendente. Ateromatosis calcificada aortocoronaria. Bocio intratorácico.